TC de tórax

Antecedentes clínicos densidad de recto en control. Se dispone tomografía computada previa del 26 de enero del 2018 para comparar. Hallazgos. Tráquea y bronquios de calibre normal, permeables. Nódulo de 3 mm subpleural (imagen 209) sin cambios. No se han agregado lesiones nodulares pulmonares ni áreas de condensación. Nódulo pleural calcificado en receso costofrénico posterior izquierdo sin variación. No se observa derrame pleural. Corazón de tamaño y configuración normales. Arteria pulmonar de calibre conservado. Tronco vasculares supraaórticos permeables. Origen de arteria vertebral izquierda desde el cayado aórtico como variante la normalidad. No se identifican adenopatías. Pared del tórax sin alteraciones. No se observan lesiones óseas destructivas. Nódulo tiroideos sin cambios.

Impresión:
Pequeño nódulo en lóbulo medio, estable. No hay variaciones respecto del control previo.